Hallazgos:
Traquea y bronquios principales permeables. Engrosamiento de la pared de la vía aérea difusa. Numerosos nódulos diminutos bilaterales bien delimitados que predominan en las regiones medias y superiores, asociados a imágenes quísticas pequeñas mal definidas, algunos de ellas con formas bizarras, con mayor número y confluentes en los lóbulos superiores. Hay respeto de la región de los senos costofrénicos. No se observan focos de condensación ni aumento de atenuación en vidrio esmerilado. Superficies pleurales lisas. Corazón de tamaño normal. Pericardio sin alteraciones. Grandes vasos mediastínicos de calibre normal. El tronco de la arteria pulmonar mide 22 mm. No se identifican linfonodos mediastínicos aumentados de tamaño. Esqueleto óseo sin alteraciones.

Impresión diagnóstica:
Enfermedad pulmonar nodular y quística con aspecto de una enfermedad de células de Langerhans.